TC DE TÓRAX

DESCRIPCIÓN DE HALLAZGOS:
Grandes vasos mediastínicos de trayecto y calibre normal. Múltiples placas ateromatosas calcificadas aórticas Pulmones bien insuflados, sin imágenes de condensación. Bandas atelectásicas subsegmentarias basales bilaterales y en el segmento inferior de la língula. Granuloma calcificado en el lóbulo superior derecho. No se observa derrame pleural. No se observa linfonodos mediastínicos aumentados de tamaño. Corazón de tamaño normal. Sonda enteral avanzada a estómago.

IMPRESIÓN:
Banda atelectásicas subsegmentarias bibasales. Ateromatosis aórtica